Tomografía computada de tórax
Hallazgos: Árbol traqueo-bronquial principal permeable. Pequeño divertículo traqueal. Bronquiectasia aislada en el segmento apical del lóbulo superior derecho. No se observa imágenes de condensación ni nódulos sospechosos. Pequeños nódulos de hasta 4 mm del lóbulo superior derecho. Superficies pleurales y pericardio sin alteraciones. Corazón de tamaño normal. Grandes vasos mediastínicos de trayecto y calibre normales. Placas de ateroma parcialmente calcificadas en aorta descendente. No se observa linfonodos mediastínicos aumentados de tamaño. Esqueleto torácico sin lesiones traumáticas ni infiltrativas evidentes. Algunas imágenes tiroideas hipodensos bilaterales, el mayor de 4 mm a derecha.
Impresión: Bronquiectasia aislada en el lóbulo superior derecho. Ateromatosis aórtica.